Hallazgos:
Árbol traqueo bronquial permeables. Leve engrosamiento bronquial bilateral sin cambios. Bandas atelectásicas bibasales. No se observa nódulos mayores de 4 mm de diámetro ni focos de condensación. No se observa signos de enfermedad intersticial. Derrame pleural laminar bilateral. Grandes vasos mediastínicos de calibre y trayecto conservados. Corazón de tamaño normal. Mínima cantidad de líquido pericárdico. No se observa linfonodos mediastínicos mayores de 10 mm de diámetro menor. Adenopatías axilares e hiliares bilaterales de similar tamaño y cuantía que en examen previo. No se observa lesiones traumáticas ni destructivas en el esqueleto torácico.

Impresión diagnóstica:
Adenopatías axilares bilaterales, estables. Derrame pleural y pericárdico laminar.